Hallazgos:
Vía aérea principal permeable. No se observa focos de condensación. Persisten las imágenes en banda parenquimatosa bibasales, asociadas a algunas bronquiolectasias por tracción y leve engrosamiento septal interlobulillar, sin panalización, de leve menor cuantía que en examen previo. Algunas osificaciones dendriformes periféricas bibasales. No se observa nódulos de carácter sospechoso, tampoco derrame pleural. Grandes vasos mediastínicos de calibre normal, calcificaciones parietales aórticas. Corazón de tamaño normal, calcificaciones coronarias, no se observa derrame pericárdico. No se observaron adenopatías. Sin lesiones óseas de carácter agresivo. Imágenes focales hepáticas y renal izquierda hipodensas que pueden corresponder a quistes.

Impresión:
Leve disminución de las opacidades pulmonares bibasales. Ateromatosis aortocoronaria.